TC DE TÓRAX

HALLAZGOS:
Ascenso del hemidiafragma izquierdo. Vía aérea principal permeable. Engrosamiento de la pared bronquial difuso central bilateral. No se observa focos de condensación. Pequeños nódulos calcificados de hasta 3 mm en el lóbulo medio, benignos. Pequeño nódulo de 2 mm en el segmento superior del lóbulo inferior izquierdo (imagen 73). Superficies pleurales y pericardio sin alteraciones. Corazón de tamaño normal. Grandes vasos mediastínicos de trayecto y calibre normales. El tronco de la arteria pulmonar mide 20 mm de diámetro. No se observa adenopatías mediastínicas. No se observa lesiones óseas traumáticas ni destructivas en el esqueleto visualizado. Reservorio en hemitórax derecho con catéter con extremo distal en vena cava superior.

IMPRESIÓN:
Pequeño nódulo pulmonar de lóbulo inferior izquierdo de naturaleza indeterminada.